Hallazgos:
Vía aérea central permeable, con escasas secreciones en tráquea distal. Extensas opacidades parcheadas en vidrio esmerilado periféricas y, en menor grado, peribroncovasculares, las más posteriores asociadas a focos de condensación. Superficies pleurales y pericardio sin alteraciones. Arteria subclavia derecha aberrante como variante. Resto de los grandes vasos mediastínicos de calibre y trayecto conservado. Ateromatosis cálcica parietal de arco y aorta descendente. Corazón de tamaño normal. Adenopatías paratraqueal inferior derecha, subcarinal e hiliar derecha de hasta 12 mm. No se observa lesiones óseas agresivas. Cambios degenerativos multisegmentarios de la columna, de predominio cervical medio. Disminución de la densidad hepática. Cálculo de 25 mm en la vesícula biliar. Calcificación en suprarrenal izquierda, de aspecto secuelar.

Impresión:
Hallazgos pulmonares altamente sugerentes de neumonía por COVID-19. Adenopatías mediastínicas e hiliares, de aspecto reactivo. Ateromatosis aorto-coronaria. Esteatosis hepática difusa. Colecistolitiasis. Calcificación suprarrenal izquierda, de aspecto secuelar.